DESCRIPCIÓN DE HALLAZGOS: Árbol tráqueo-bronquial principal permeable, con algunas secreciones mucosas en su interior. No se observa imágenes de condensación ni nódulos pulmonares sospechosos. Tenues áreas de vidrio esmerilado en los segmentos basales derechos. Persiste sin cambios significativos, la atelectasia parcial del lóbulo superior derecho, asociado a bronquiectasias cilíndricas y quísticas con áreas de impactación mucosa y bronquiolitos, la atelectasia total del lóbulo medio, con presencia de bronquiectasias varicosas y las bronquiectasias en el lóbulo inferior derecho. No se observa derrame pleural ni pericárdico. Corazón de tamaño normal. Disminución de calibre de la rama de la arteria pulmonar para los lóbulos superior derecho y medio, con aporte arterial sistémico de una rama bronquial que nace en el arco aórtico distal y en una rama de la arteria mamaria interna derecha, sin cambios. Restantes grandes vasos mediastínicos de trayecto y calibre conservados. Placas ateromatasas calcificadas aórticas. No se identifica linfonodos mediastínicos aumentados de tamaño. No se observa lesiones óseas traumáticas ni infiltrativas. Nódulo calcificado hepático compatible con quiste hidatídico sin cambios.
IMPRESIÓN: Tenues áreas de vidrio esmerilado en el lóbulo inferior derecho de aspecto inflamatorio-infeccioso. Atelectasia del lóbulo medio y del lóbulo superior derecho, asociado a bronquiectasias de aspecto secuelar, con presencia de circulación colateral sistémica, sin cambios significativos.